Informe de TC de tórax

Descripción de hallazgos:
Examen limitado por artefacto de movimiento respiratorio. Vía aérea principal permeable. Leve engrosamiento bilateral de las paredes bronquiales. No se observa focos de condensación. Nódulos pulmonares de 6 mm en segmento basal posterior y de 4 mm en segmento basal anteromedial del lóbulo inferior izquierdo. No se observa derrame pleural. Grandes vasos mediastínicos de calibre conservado. Corazón de tamaño normal. Linfonodos mediastínicos e hiliares de tamaño normal.

Impresión diagnóstica:
Pequeños nódulos pulmonares del lóbulo inferior izquierdo de naturaleza indeterminada.